TC de tórax

Hallazgos:
Árbol traqueo-bronquial principal permeable. No se observa imágenes de condensación. Bandas atelectásicas en el lóbulo medio. Pequeño nódulos sólido de 2 mm en el segmento apical del lóbulo superior derecho (imagen 106) y de 4 mm en el lóbulo medio (imagen 146), sin cambios. No han aparecido otros nódulos. Cambios fibróticos focales en el parénquima de la región medial del lóbulo inferior derecho, en relación con osteofitos marginales de la columna vertebral. Superficies pleurales y pericardio sin alteraciones. Corazón de tamaño normal. Grandes vasos mediastínicos de trayecto y calibre normales. Ateromatosis calcificada aórtica y de vasos coronarios. No se observa linfonodos mediastínicos aumentados de tamaño. Esqueleto torácico sin lesiones traumáticas sin infiltrativas evidentes.

Impresión diagnóstica:
Pequeños nódulos pulmonares derechos sin cambios. Ateromatosis calcificada aortica y de vasos coronarios.